TOMOGRAFÍA COMPUTADA DE TÓRAX

HALLAZGOS:
Tráquea y bronquios principales permeables. Condensación y atelectasia completa del lóbulo inferior derecho, sin cambios. Condensación extensa del lóbulo inferior izquierdo, no presente en examen previo. Persisten sin cambios opacidades en vidrio esmerilado del lóbulo superior izquierdo. Hidroneumotórax derecho sin cambios significativos. En el espesor del derrame se observa zonas de mayor densidad que posiblemente corresponden a coágulos. Derrame pleural izquierdo de mayor volumen con extensión a la cisura e imágenes redondeadas convexas sugerentes de loculación. Drenaje pleural derecho bien posicionado. No se observa linfonodos mediastínicos aumentados de tamaño. Corazón de tamaño normal. Grandes vasos mediastínicos de calibre normal. Múltiples placas de ateroma calcificadas aorticas. Catéter venoso central subclavio derecho cuyo extremo distal está en vena cava superior derecha. Esqueleto torácico sin lesiones sospechosas.

IMPRESIÓN:
Foco de condensación basal izquierdo no presente en examen previo asociado a aumento del derrame pleural ipsilateral con signos de loculación. Hidroneumotórax derecho sin variaciones significativas.